Informe de TC de tórax
Descripción de hallazgos: Adquisición en espiración y artefacto de movimiento respiratorio, que disminuye la calidad de imagen. Árbol traqueobronquial principal permeable. No se observa foco de condensación ni nódulos pulmonares sospechosos. Trazas de enfisema centrolobulillar y paraseptal leve en los ápices. Grandes vasos mediastínicos de calibre normal. Vasos supraaórticos de trayecto tortuoso. Ateromatosis de aorta y vasos supraaórticos, predominantemente no calcificada. Corazón de tamaño normal, sin derrame pericárdico. Linfonodos de 5 mm periesofágico izquierdo y en cadena mamaria interna derecha. Glándula tiroides aumentada de tamaño, con predominio del lóbulo izquierdo y varios nódulos hipovasculares bilaterales, el de mayor tamaño a izquierda, mide 19 mm. Esófago dilatado, con abundante contenido líquido. Esqueleto torácico sin lesiones de aspecto agresivo.
Impresión diagnóstica: Pequeña adenopatía en cadena mamaria interna derecha. Mínimo enfisema pulmonar. Ateromatosis aórtica y de vasos supraaórticos. Bocio nodular.